TC de tórax

Descripción de hallazgos:
Árbol traqueo-bronquial principal permeable. Discretas atelectasias bibasales subsegmentarias. No se identifican imágenes de condensación. Persiste sin cambios significativos nódulo de hasta 4-5 mm en el segmento basal posterior del lóbulo inferior izquierdo (imagen 209). Superficies pleurales y pericardio sin alteraciones. Corazón de tamaño normal. Grandes vasos mediastínicos de tamaño y calibre conservados. No se observan linfonodos mediastínicos aumentadas de tamaño. Esqueleto torácico sin lesiones traumáticas ni infiltrativas evidentes.

Impresión:
Examen sin evidencias de diseminación en el tórax de su enfermedad de base.